TC de tórax

Hallazgos:
Árbol traqueobronquial principal permeable. No se observan focos de condensación. Algunos nódulos y opacidades nodulares pulmonares bilaterales de hasta 5 mm, que no han variado significativamente de tamaño respecto a TC previo. Persiste opacidad lineal en relación a cisura menor sin cambios. No se observa derrame pleural ni neumotórax. Grandes vasos mediastínicos de trayecto y calibre normales. Corazón de tamaño normal. No se observa derrame pericárdico. No se observan linfonodos mediastínicos aumentados de tamaño. Pequeña hernia hiatal por deslizamiento. Fracturas costales bilaterales de aspecto antiguo.

Impresión:
Nódulos pulmonares bilaterales estables en tamaño.